Descripción de hallazgos:
Árbol traqueo-bronquial principal permeable. Pulmones sin imágenes de condensación. Persiste el leve retículo periférico y basal bilateral, asociado a escasas bronquiectasias y bronquiolectasias con contenido aéreo, sin cambios significativos. No ha aparecido panalización. Nódulo subpleural de 4 mm en el segmento anterior del lóbulo superior derecho, sin cambios. Superficies pleurales y pericardio sin alteraciones. Electrodos epipericárdicos. Corazón levemente aumentado de tamaño expensas de cavidades derechas. Grandes vasos mediastínicos de trayecto y calibre normales. Placas de ateroma calcificadas en el arco aórtico, troncos supraaórticos y arterias coronarias. Las múltiples adenopatías hiliares pulmonares, mediastínicas y axilares bilaterales impresionan de leve mayor tamaño y similares en número, algunas con centro hipodenso. A modo de ejemplo, las adenopatías hiliares derechas miden hasta 14 mm (previamente 11 mm). Alambres de esternotomía continuos. Esqueleto torácico sin lesiones destructivas ni infiltrativas evidentes.

Impresión:
Signos de enfermedad pulmonar intersticial difusa fibrótica, sin variaciones significativas. Nódulo subpleural derecho, sin cambios. Múltiples adenopatías hiliares, mediastínicas y axilares bilaterales, de leve mayor tamaño. Ateromatosis aortocoronaria y de troncos supraaórticos. Cardiomegalia leve.